Informe de TC de tórax
Descripción de hallazgos: Arbol tráqueo bronquial principal permeable. Tubo oro traqueal a 43 mm. de la carina. Sonda enteral avanzada a abdomen. Grandes vasos mediastínicos de calibre y trayecto normal. Arteria pulmonar a nivel de la bifurcación mide 28 mm. Pulmones adecuadamente insuflados. Se observan imágenes de condensación en ambas bases determinadas por atelectasia que comprometen segmentos basales de ambos lóbulos inferiores. En ambas regiones apicales, mayor a izquierda, se observan algunas imágenes lineales asociadas a bronquiectasias por tracción sugerente de lesión cicatricial. Nódulo pulmonar sólido de 3 mm. en segmento posterior de lóbulo superior derecho. No se observan linfonodos mediastínicos aumentados de tamaño. Leve derrame pleural bilateral. Corazón de tamaño normal.
Impresión: Atelectasia bibasal. Leve derrame pleural bilateral. Nódulos pulmonar apical derecho de aspecto indeterminado. Ateromatosis aórtica.